Informe de TC de tórax

Descripción de hallazgos:
Vía aérea principal tráqueo bronquial permeable. Enfisema pulmonar leve. Han regresado las opacidades de vidrio esmerilado y relleno alveolar visible previamente. Pequeño nódulo sub-sólido (imagen 43) de 6 mm. Superficies pleurales y pericárdicas sin alteraciones. Corazón de tamaño normal. Grandes vasos mediastínicos de calibre y trayecto normal. El tronco de la arteria pulmonar mide 25 mm., y la aorta ascendente mide 35 mm. Calcificaciones en arco aórtico. No se observa linfonodos mayores a 10 mm. de diámetro. Esqueleto óseo sin alteraciones destructivas. Se observan cambios degenerativos a nivel de la columna torácica.

Impresión diagnóstica:
Regresión prácticamente completa del compromiso pulmonar visible en tomografía previa.